Tomografía computada de tórax

Hallazgos:
Árbol traqueo-bronquial principal permeable. Condensación en el lóbulo inferior izquierdo, mayor en los segmentos basal posterior y lateral, asociado a mínimo derrame pleural. Densidades centrolobulillares y opacidades focales en vidrio esmerilado peribronquial en el segmento posterior del LSD y superior del LID. Bandas atelectásicas basales derechas. Corazón de tamaño normal. No se observa derrame pericárdico. Leve dilatación del tronco de la arteria pulmonar, mide 31 mm de diámetro. El resto de los grandes vasos mediastínicos son de trayecto y calibre normales. No se observan linfonodos mediastínicos aumentados de tamaño. Esqueleto óseo torácico sin lesiones destructivas. Escoliosis de la columna dorsal, de convexidad derecha. Disminución de la densidad del hígado, especialmente marcada en el lóbulo hepático derecho, compatible con esteatosis. Bazo aumentado de tamaño, mide 13 cm.

Impresión diagnóstica:
Condensación del lóbulo inferior izquierdo, asociado a mínimo derrame pleural. Densidades centrolobulillares y opacidades focales en vidrio esmerilado en los lóbulos superior e inferior derechos, de aspecto inflamatorio. Leve dilatación del tronco de la arteria pulmonar. Esteatosis hepática. Leve esplenomegalia.